TOMOGRAFÍA COMPUTADA DE TÓRAX
HALLAZGOS: Árbol traqueobronquial permeable. Patrón de mosaico pulmonar bilateral, con áreas hipodensas con menor vascularización, que representa atrapamiento aéreo en estudio en espiración. No se observa focos de condensación ni nódulos pulmonares sospechosos. Opacidad nodular de 6 mm subpleural en el segmento superior del lóbulo inferior derecho, inespecífica (im 72, serie prono). No se visualizan adenopatías mediastínicas ni derrame pleural. Pequeños linfonodos hiliares derechos de 4 mm. Grandes vasos mediastínicos de calibre y trayecto normales. Corazón de tamaño normal. No se observan lesiones óseas torácicas traumáticas o destructivas. Nódulos tiroideos hipodensos bilaterales de hasta 8 mm. Pequeña hernia diafragmática posterior derecha, con contenido adiposo.
IMPRESIÓN: Signos de bronquiolitis constrictiva. Nódulos tiroideos.